TC de tórax
Hallazgos: Leve artefacto de movimiento respiratorio, que degrada la calidad de la imagen. Aorta torácica permeable, sin imágenes espontáneamente hiperdensas ni flap de disección, presenta placas ateromatosas parcialmente calcificadas parietales, así como en troncos supraaórticos, los que se encuentran elongados. Aumento de calibre de la aorta ascendente hasta 50 mm. Dilatación sacular de la pared lateral del arco aórtico de aproximadamente 14 x 12 mm. Origen de los troncos supraaórticos, tronco celíaco, arteria mesentérica superior y arterias renales permeables. Tronco de la arteria pulmonar de calibre normal. Corazón de tamaño conservado. Linfonodos mediastínicos de tamaño normal. Vía aérea principal permeable. Algunas bronquiectasias cilíndricas y quísticas en lóbulo medio y lóbulos inferiores. No se observa focos de condensación. Enfisema centrolobulillar bilateral, de predominio en los lóbulos superiores. Opacidades mal definidas en vidrio esmerilado en la periferia del lóbulo superior derecho. Nódulo de 7 mm en segmento basal posterior del lóbulo inferior derecho. Fenómenos atelectásicos en los lóbulos inferiores. No se observa derrame pleural ni neumotórax. Aumento de tamaño de la glándula tiroides, con una imagen nodular hipodensa de 8 mm en el lóbulo izquierdo. Aumento difuso de la densidad hepática. Imágenes focales hepáticas hipodensas de aspecto quístico de hasta 8 mm y otras con realce nodular centrípeto, de hasta 26 mm en el segmento V. Pequeña hernia hiatal por deslizamiento.
Impresión: Aneurisma de aorta ascendente. Dilatación focal sacular del arco aórtico. Ateromatosis cálcica aórtica y de troncos supraaórticos. Opacidades focales en vidrio esmerilado en el lóbulo superior derecho, posiblemente de naturaleza inflamatoria. Enfisema pulmonar. Bronquiectasias bilaterales. Lesiones focales hepáticas compatibles con hemangiomas y pequeños quistes. Aumento difuso de la densidad hepática, inespecífico ¿uso de amiodarona? Bocio.